HALLAZGOS:
Tubo traqueal bien situado. Bronquios principales permeables. Moderado derrame pleural bilateral, tabicado en el lado derecho particularmente en la región superior, con leve engrosamiento pleural irregular. Condensación en los lóbulos inferiores asociado a derrame. Grandes vasos de trayecto normal. Aumento de calibre del tronco de la arteria pulmonar, mide 32 mm. Corazón aumentado de tamaño. Electrodos marcapaso. Prótesis valvular mitral. Linfonodos hiliares y mediastínicos de tamaño normal. Suturas metálicas esternales.

IMPRESIÓN DIAGNÓSTICA:
Derrame pleural bilateral moderado, tabicado a derecha. Condensación y atelectasia en los lóbulos inferiores asociado a derrame. Cardiomegalia. Prótesis valvular. Aumento de calibre del tronco de la arteria pulmonar.